TOMOGRAFÍA COMPUTADA DE TÓRAX
HALLAZGOS: Árbol tráqueo-bronquial principal permeable. Tubo endotraqueal a 2,4 cm de la carina. Sonda enteral en lumen esofágico avanzada hacia abdomen. Grandes vasos mediastínicos de trayecto y calibre normal. Pulmones bien insuflados. Existe condensaciones en segmentos basales posterior bilaterales, mayor a izquierda, a este lado asociado a banda atelectasica subsegmentaria. Estas condensaciones son periféricas, laminares y sin una clara distribución segmentaria. No se observa derrame pleural. No se observa linfonodos mediastínicos aumentados de tamaño. Corazón de tamaño normal. Esqueleto torácico indemne.
IMPRESIÓN DIAGNÓSTICA: Pequeñas condensaciones y atelectasias de los segmentos basales posteriores bilaterales, que impresionan como fenómenos hipoventilatorios.